Tomografía computada de tórax

Hallazgos:
Artefacto de movimiento que limita parcialmente el estudio. Vía aérea central permeable. Leve enfisema paraseptal. Múltiples opacidades en vidrio esmerilado de distribución predominantemente periférica que comprometen todos los lóbulos pulmonares, en mayor grado, LM e inferior izquierdo, en éste último con foco de condensación asociado. Retículo subpleural con bronquielectasias por tracción, mayor en língula, LM y segmentos anteriores de lóbulos superiores. Leve engrosamiento pleuropulmonar de los casquetes apicales. No observo nódulos sopechosos categóricos. Tampoco hay evidencia de derrame pleural ni pericárdico. Corazón de tamaño normal. Calcificacionescoronarias. Grandes vasos mediastínicos de calibre normal. Troncos supraórticos elongados. Origen común de carótida común izquierda y tronco braquicefálico derecho como variante. Placas cálcicas parietales en aorta y troncos supraórticos. No se observa adenopatías mediastínicas. Pequeña hernia hiatal. No se observa lesiones óseas agresivas. Cambios degenerativos multisegmentarios de la columna vertebral evaluable, mayor en segmento cervical medio-bajo con retrolistesis de C5.

Impresión:
Hallazgos altamente sugerentes de neumonía por COVID-19. Signos de enfermedad intersticial con elementos de fibrosis, que se sugiere evaluar una vez resuelto el cuadro agudo. Leve enfisema pulmonar. Ateromatosis aortocoronaria y de troncos supraórticos. Pequeña hernia hiatal. Cambios degenerativos de la columna cervical con retrolistesis C5.